Informe de TC de tórax

Descripción de hallazgos:
Se obtiene contraste adecuado de arteria pulmonar hasta ramas segmentarias. No se identifica defecto de llene sugerente de trombo. Tronco de la arteria pulmonar de calibre normal. No se observa dilatación del VD. Numerosos focos de atenuación en vidrio esmerilado parcheados, más a derecha, bandas subpleurales e imágenes de condensación de distribución periférica y peribroncovascular en las bases , con características sugerentes de organización. No se observa derrame pleural. Tráquea y bronquios principales permeables. Algunos linfonodos subcarinales e hiliares discretamente aumentado de tamaño. Calcificaciones parietales aórticas. Colelitiasis. Alteración del contorno del riñón izquierdo lo que puede estudiarse en diferido.

Impresión diagnóstica:
Hallazgos compatibles con neumonía multifocal patrón típico COVID19., con signos sugerentes de organización en los lóbulos inferiores. Sin evidencia de tromboembolia pulmonar.